Tomografía computada de tórax
Descripción de hallazgos: Tráquea y bronquios de calibre normal, permeables. Nódulos calcificados de 7 mm en segmento medial del lóbulo medio, de 9 mm en segmento posterior del lóbulo superior derecho subpleural, de 7 mm en segmento basal anterior del lóbulo inferior derecho, de 4 mm en el segmento basal posterior del lóbulo inferior izquierdo, de 3 mm en el segmento apicoposterior de lóbulo superior izquierdo y otros nodulillos menores de 4 mm. No se identifica áreas de condensación ni derrame pleural. Corazón de tamaño y configuración normales. Arteria pulmonar de calibre normal. Aorta de calibre normal. No se han agregado adenopatías en mediastino ni axilas. Calcificación densa de 3 mm en pared anterior del tórax a izquierda, en el tejido celular subcutáneo. No se identifica lesiones óseas destructivas. Osteopenia difusa. Osteocondrosis multisegmentaria en columna vertebral y osificación del ligamento longitudinal anterior vertebral dorsal bajo. Reservorio de quimioterapia pectoral derecho con catéter con extremo distal en vena cava superior.
Impresión: Nódulos pulmonares calcificados bilaterales que pueden corresponder a compromiso secundario. Nódulo calcificado en tejido adiposo subcutáneo torácico izquierdo, inespecífico.